Tomografía computada de tórax

Hallazgos:
Se logra adecuado contraste a nivel de arteria pulmonar y ramas segmentarias. No se observan defectos de llene sugerentes de trombos. Arteria pulmonar a nivel de la bifurcación de calibre normal (24mm). Árbol tráqueo-bronquial principal permeable. Grandes vasos mediastínicos de trayecto y calibre normal. Ha aparecido un foco de condensación en el lóbulo inferior derecho que se ha agregado al compromiso previo. No es posible precisar si corresponde a la patología primaria o un cuadro de sobre infección. El compromiso hiliar y mediastinico no presenta cambios significativos. No se observa derrame pleural.

Impresión diagnóstica:
Examen negativo para tromboembolismo pulmonar.